TOMOGRAFÍA COMPUTADA DE TÓRAX

DESCRIPCIÓN DE HALLAZGOS:
Al comparar con examen anterior del 21 de Julio, han disminuido levemente las condensaciones pulmonares en ambos lados que comprometen principalmente los lóbulos superiores y que presentan en su interior focos hipodensos que sugieren necrosis. No se han agregado otros focos de condensación. Al lado derecho ha aumentado levemente el derrame y al lado izquierdo ha disminuido levemente, en este último con evidencias de leve engrosamiento pleural y loculación. Grandes vasos de configuración y calibre conservados, sin variaciones. Linfonodos mediastínicos sin cambios. Vía venosa con extremo en vena cava. Bazo difusamente aumentado de tamaño.

IMPRESIÓN:
Leve disminución de tamaño de las condensaciones pulmonares bilaterales. Derrame pleural bilateral, con signos de loculación en el lado izquierdo.